TC de tórax

Hallazgos:
Árbol tráqueo-bronquial principal permeable. Engrosamiento pleural irregular en los lóbulos superiores, asociado a opacidades reticulares periféricas y algunas bronquiolectasias por tracción. Tenue opacidad en vidrio esmerilado que compromete los lóbulos inferiores en forma difusa. No se observa áreas de panalización. Mínimo enfisema paraseptal. No se observa focos de condensación. Pequeño nódulo poligonal en relación a la cisura menor, con aspecto de linfonodo. No se observa nódulos sólidos de aspecto sospechoso. Corazón de tamaño normal. No se observa derrame pleural. Pericardio sin alteraciones. El tronco de la arteria pulmonar mide 23 mm de diámetro. El resto de los grandes vasos mediastínicos de trayecto y calibre normales. No se observa adenopatías mediastínicas. Linfonodos hiliares bilaterales aumentados de tamaño hasta 9 mm. Esqueleto torácico sin lesiones traumáticas ni infiltrativas evidentes. Pequeña hernia hiatal por deslizamiento.

Impresión diagnóstica:
Enfermedad pulmonar difusa con elementos de fibrosis inconsistente con UIP. Adenopatías hiliares. Pequeña hernia hiatal. Enfisema pulmonar leve.